HALLAZGOS:
Nódulo de 4 mm de diámetro en el segmento basal anterior derecho, sin cambios significativos respecto a examen previo. Nódulo calcificado de aspecto residual en segmento anterior de lóbulo superior derecho. Tractos fibrosos de aspecto cicatricial en lóbulo superior izquierdo y en ambos lóbulos inferiores sin variaciones significativas con respecto a examen anterior. Imágenes de enfisema centro lobulillar y paraseptal de similar cuantía que examen anterior. La imagen sugerente de atelectasia redonda del lobulo inferior izquierdo no ha variado. Engrosamiento pleural calcificado también en segmento basal izquierdo sin cambios. Engrosamientos nodulares subpleurales en hemitórax izquierdo de similar número y tamaño que estudio anterior. Árbol traqueo bronquial principal de calibre normal, permeables. No se observan linfonodos mediastínicos mayores a 10 mm. Corazón de tamaño normal, no se observa derrame pericárdico. Tenues calcificaciones parietales aórticas y coronarias. No se observa derrame pleural.

IMPRESIÓN:
Lesiones pulmonares y pleurales sin variaciones con respecto a controles previos.